Informe de TC de tórax
Descripción de hallazgos: Adecuada insuflación pulmonar. No se identifican focos de condensación. Nódulos en vidrio esmerilado de 5 mm en segmento apicoposterior del lóbulo superior izquierdo (imagen 133), de 4mm en segmento superior del lóbulo inferior derecho (imagen 180) y de 5mm en segmento basal lateral del lóbulo inferior derecho (imagen 232). Pequeñas opacidades nodulares pulmonares bilaterales de entre 2 y 5 mm, de morfología poligonal o adosados a las cisuras (p.ej. imágenes 125, 170, 176, 178, 183, 189, 223 y 258), que pueden corresponder a linfonodos intrapulmonares. Corazón de tamaño normal. Grandes vasos mediastínicos de calibre y trayecto conservado. No se identifican adenopatías mediastínicas. Linfonodos axilares derechos algo prominentes conservando su hilio graso habitual, miden hasta 12 mm en su eje axial menor. Esqueleto torácico sin lesiones agresivas evidentes.
Impresión: Nódulos pulmonares subsólidos, de naturaleza indeterminada. Adenopatías axilares derechas, inespecíficas.